Informe de TC de tórax

Antecedentes:
Obs tromboembolismo pulmonar.

Hallazgos:
En el territorio vascular pulmonar no se observan defectos de llene que sugieran trombos. El tronco de la arteria pulmonar mide 33 mm. Corazón de tamaño normal, sin signos sobrecarga derecha. No se observan trombos intracavitarios. Catéter venoso con extremo insinuado en la aurícula derecha. Aorta de trayecto y calibre normal. Vía aérea permeable. Parénquima sin focos de condensación ni nódulos mayores de 5 mm. Leve derrame pleural bilateral mayor a izquierda y atelectasia pasiva pulmonar adyacente. Adenopatías mediastínicas que ocupan todos los compartimentos. Estructura ósea sin lesiones destructivas o infiltrativas. Linfonodos cervicales inferiores discretamente aumentados de tamaño. Linfonodos axilares de tamaño normal. Hipodensidad mal delimitada en el lóbulo hepático derecho. Atrofia renal bilateral. Estructura ósea sin lesiones destructivas o infiltrativas.

Impresión:
Examen sin evidencia de tromboembolismo pulmonar. Aumento de calibre de la arteria pulmonar. Adenopatías mediastínicas. Derrame pleural bilateral leve, mayor a izquierda. Hipodensidad hepática en el lóbulo derecha no caracterizable con este estudio.